Tomografía computada de tórax
Hallazgos: Árbol traqueo-bronquial principal permeable. Pulmones sin imágenes de condensación. Persiste el nódulo de 4 mm en el segmento basal lateral del lóbulo inferior izquierdo de 4 mm, sin cambios. Superficies pleurales y pericardio sin alteraciones. Corazón aumentado de tamaño. Ateromatosis calcificada aortica, supraaórtica y coronaria. La vena yugular interna izquierda es pequeña, ¿trombosis crónica?. Restantes vasos mediastínicos de trayecto y calibre normales. No se observa linfonodos mediastínicos aumentados de tamaño. Esqueleto torácico sin lesiones traumáticas ni infiltrativas evidentes. Engrosamiento de las cápsulas articulares glenohumerales y calcificaciones en las partes blandas perihumerales derechas. Tiroides pequeña.
Impresión: Nódulo pulmonar izquierdo inespecífico, que no ha presentado cambios respecto a estudio previo. Cardiomegalia. Ateromatosis calcificada aortica, vasos supraaórticos y coronaria.